Tomografía computada de tórax

Hallazgos:
Árbol traqueobronquial permeable. Pequeño divertículo traqueal. Distorsión de arquitectura pulmonar, con disminución de volumen del pulmón derecho, que se asocia a bronquiectasias varicosas y quísticas del lóbulo superior derecho y del segmento superior del lóbulo inferior izquierdo. Algunos nódulos calcificados bilaterales, el mayor de 8mm en língula. Extenso patrón de vidrio esmerilado bilateral, de distribución parcheada, que en lóbulo inferior derecho confluyen en pequeños focos de condensación. En el lóbulo inferior izquierdo algunos a que en el distribución centrolobulillar. Engrosamiento de paredes bronquiales de segmentos basales. No se observan zonas de atrapamiento aéreo. No se identifica derrame pleural. Pericardio sin alteraciones. Corazón de tamaño normal. Arteria pulmonar levemente dilatada de 34mm, resto de grandes vasos mediastínicos de trayecto y calibre conservado. Placas de calcio en arterias coronarias. No se observan linfonodos mediastínicos aumentados de tamaño. Esqueleto torácico sin lesiones de aspecto infiltrativo.

Impresión diagnóstica:
Extenso patrón en vidrio esmerilado de predominio en los lóbulos inferiores y algunos focos de relleno alveolar, compatible con proceso inflamatorio, de probable etiología infecciosa. Una enfermedad pulmonar secundaria a drogas parece menos probable. Atelectasia cicatricial y bronquiectasias en el pulmón derecho, compatibles con antecedente de tuberculosis Pulmonar.